Descripción de hallazgos: Examen limitado por artefacto de movimiento respiratorio y adquisición en espiración. Pulmones hipoinsuflados. Cánula de traqueostomía a 30 mm de la carina. Tráquea y bronquios fuentes permeables. Secreciones abundantes en el lumen del bronquio lobar inferior izquierdo, con extensión a bronquios segmentarios. Opacidades en vidrio esmerilado subpleural en segmentos posteriores de ambos pulmones, de aspecto hipoventilatorio. No se observan focos de condensación ni nódulos. Superficies pleurales y pericardio sin alteraciones. Corazón de tamaño normal. Grandes vasos mediastínicos de trayecto y calibre normales. No se visualiza contraste en la vena yugular interna derecha, lo que puede reflejar secuela de trombosis. No se observan linfonodos mediastínicos aumentados de tamaño. Esqueleto torácico sin lesiones. Trayectos de catéteres de derivación en el plano adiposo subcutáneo de la pared torácica anterior.